TC de tórax

Hallazgos:
Examen limitado por artefactos de movimiento lo que impide una adecuada visualización de ramas subsegmentarias. Se obtiene una adecuada opacificación de la arteria pulmonar y sus ramas, no se observan imágenes endoluminales sugerentes de trombosis. Tronco de arteria pulmonar de calibre normal (2,8 cm) Árbol tráqueo-bronquial principal permeable. Grandes vasos mediastínicos de trayecto y calibre normal. Enfisema centrolobulillar de predominio en lóbulos medio y superiores. Se observa patrón en mosaico en ambos campos pulmonares probablemente de perfusión. Opacidades reticulolobulillares en língula y lóbulo medio derecho. Atelectasia y condensación del segmento superior de la língula. Moderado derrame pleural a derecha y ñeve derrame pleural izquierda el que se ubica en la cisura mayor. Adenopatías paratraqueales de hasta 2,4 cms Cardiomegalia, relación VI/VD mayor a 1, se observa reflujo del medio de contraste hacia vena cava superior, venas acigos y venas suprahepáticas. No se observa derrame pericárdico. Suturas metálicas esternales continuas. Marcapasos con electrodos ubicados en aurícula y ventrículo derechos.

Impresión:
Examen negativo para TEP. Enfisema centrolobulillar. Atelectasia del segmento superior de la língula. Derrame pleural bilateral, moderado a derecha y cisural a izquierda. Cardiomegalia asociado a signos de insuficiencia cardiaca.